Informe de TC de tórax

Hallazgos:
Examen técnicamente adecuado, con buena opacificación de la arteria pulmonar y sus ramas. No se observan defectos de llene en el árbol arterial pulmonar compatibles con trombos. Tronco de la arteria pulmonar mide 21 mm de diámetro. Cámaras cardíacas de tamaño conservado, con relación VD/VI menor a 1. Grandes vasos mediastínicos sin alteraciones. Árbol traqueo-bronquial principal permeable. No se identifican imágenes de condensación ni nódulos sospechosos. Banda atelectásica subsegmentaria del segmento medial del lóbulo medio. No observo linfonodos mediastínicos mayores de 10 mm. Superficies pleurales y pericardio sin alteraciones. Foco de enostosis del arco posterior de la séptima costilla derecha. Diminución de los coeficientes de atenuación del hígado, compatible con esteatosis.

Impresión:
Examen sin evidencias de tromboembolismo pulmonar.